TC de tórax
Descripción de hallazgos: Árbol traqueo-bronquial principal permeable. Pulmones adecuadamente insuflados, sin imágenes de condensación ni nódulos. Atelectasias subsegmentarias bibasales y de la língula. Superficies pleurales y pericardio sin alteraciones. Mínimo derrame pleural izquierdo. Corazón de tamaño normal. Grandes vasos mediastínicos de trayecto y calibre normales. No se observan linfonodos mediastínicos aumentados de tamaño. Linfonodo hiliar derecho parcialmente calcificado. Esqueleto torácico sin lesiones óseas traumáticas ni agresivas. Colecistolitiasis.
Impresión: Esqueleto torácico sin lesiones óseas traumáticas. Atelectasias subsegmentarias bibasales y de la língula. Mínimo derrame pleural izquierdo. Colecistolitiasis.